TC de tórax

Hallazgos:
Se obtienecontraste moderado de la arteria pulmonar, pero dentro de los rangos para diagnostico de trombo agudo (mas de 100 UH). Tronco de la arteria pulmonar de diámetro normal de hasta 22 mm. No se identifican imágenes de trombo hasta ramas segmentarias. La relación de diámetro entre el ventrículo derecho y el ventrículo izquierdo es menor a uno. Aorta torácica y troncos arteriales supraaórticos de calibres normales y permeables. Algunas calcificaciones parietales aórticas. Árbol traqueobronquial principal de calibre conservado y permeable. Nódulo pulmonar de 7 mm en el segmento anterior del lóbulo superior izquierdo y otro de 5 mm en el apicoposterior. Nódulo subpleural de 3 mm en el segmento posterior del lóbulo inferior izquierdo. Corazón de tamaño normal sin derrame pericárdico con calcificaciones en arterias coronarias. No se observa derrame pleural ni neumotórax.

Impresión diagnóstica:
Examen negativo para tromboembolismo pulmonar. Ateromatosis cálcica aórtica y coronaria. Nódulos pulmonares izquierdos de naturaleza indeterminada.